TOMOGRAFÍA COMPUTADA DE TÓRAX
DESCRIPCIÓN DE HALLAZGOS: Tráquea y bronquios permeables, de calibre conservado. Cambios post actínicos en el lóbulo superior izquierdo. En el segmento anterior del lóbulo superior izquierdo ha aparecido un nódulo de 14 mm de diámetro, con centro hipodenso. En el resto del parénquima no se observan otros nódulos. Opacidades de aspecto atelectásico basal bilateral. Corazón y grandes vasos sin cambios. En el mediastino se observa dilatación del esófago con engrosamiento irregular, de mayor magnitud que en el estudio previo y que se adenopatías periesofágicas adyacentes con centro necrótico, mal delimitadas, de hasta 13 mm. Adenopatía paratraqueal sin cambios de tamaño. No se observan lesiones óseas.